Hallazgos: Tráquea permeable. Disminución de volumen, bandas retráctiles parenquimatosas, bronquiectasias por tracción en el lóbulo superior derecho y lóbulo medio, con densidades centrolobulillares por impactación mucosa de la vía aérea pequeña. Pulmón izquierdo hiperinsuflado. . Enfisema paraseptal y centrolobulillar bilateral. No se observa imágenes de condensación ni derrame pleural. Leve engrosamiento pleural apical en lóbulos superiores. Grandes vasos mediastínicos de trayecto y calibre normales, con placas de ateroma calcificadas en aorta, troncos supraaórticos y arterias coronarias. No se observa linfonodos mediastínicos aumentados de tamaño. Corazón de tamaño normal.
Impresión: Atelectasia y cambios de aspecto cicatricial del lóbulo superior derecho y lóbulo medio. Enfisema pulmonar. Ateromatosis cálcica de aorta, troncos supraaórticos y arterias coronarias.